Hallazgos: Moderado neumomediastino que compromete el mediastino anterior y medio, extendiéndose desde el espacio retrofaríngeo a nivel cervical hasta el diafragma. No se observa discontinuidad esofagica evidente por este examen. Árbol tráqueo-bronquial principal permeable. Pulmones bien insuflados, sin imágenes de condensación ni nódulos. No se observa derrame pleural ni neumotórax. Aorta torácica de calibre y trayecto conservados en todos sus segmentos. No se observan defectos de llene sugerentes de trombos en la arteria pulmonar Grandes vasos mediastínicos de trayecto y calibre normal. Cámaras cardiacas de tamaño normal, sin desviación de septo y con relación VD/VI menor a 1. No se observa derrame pericardico. No se observa linfonodos mediastínicos aumentados de tamaño. En cortes abdominales se observan lesiones focales hepáticas de hasta 16mm que presentan realces nodular discontinuo periférico similar a los vasos.
Impresión: Moderado neumomediastino que compromete el mediastino anterior y medio, extendiéndose desde el espacio retrofaríngeo a nivel cervical hasta el diafragma